Informe de TC de tórax

Hallazgos:
Cambios postquirúrgicos de interposición enteral mediastínica anterior retroesternal y faringo-entero anastomosis en región cervical lateral izquierda. Colección cervicotorácica posterolateral a la tráquea, con nivel líquido, de 38 mm de diámetro en su eje transverso y 78 mm longitudinal. Su extremo proximal está en estrecha relación con la sutura de cierre de muñón esofáfico proximal. Imagen con densidad de partes blandas adyacente a la colección y que se introduce en el parénquima pulmonar a nivel del segmento posterior del lóbulo superior derecho. Adyacente a esto se observa imagen nodular en el segmento apical del LSD de 13 mm de centro hipodenso, posiblemente adenopatía intrapulmonar intrapulmonar reactiva. Vía aérea principal permeable. Derrame pleural izquierdo de moderada cuantía y leve a derecha intracisural. Corchete metálico en cavidad pleural derecha Grandes vasos mediastínicos permeables y de calibre conservado. Corazón de tamaño normal. No se observa derrame pericárdico. No se identifica adenopatías hiliares o mediastínicas. Esqueleto sin lesiones.

Impresión:
Colección mediastínica superior retrotraqueal, en estrecha relacion con muñón esofágico proximal, con aparente extensión a pulmón derecho.